Tomografía computada de tórax
Hallazgos: Árbol traqueo bronquial principal permeable. Pequeño traqueocele posterolateral derecho de 7 mm. No se observan focos de condensación ni nódulos sospechosos. Pequeño nódulo sólido subpleural, de morfología poligonal de 2 mm en segmento posterior del lóbulo superior derecho (imagen 105), sugerente linfonodo intrapulmonar. Superficies pleurales y pericardio sin alteraciones. Corazón de tamaño normal. Grandes vasos mediastinicos de trayecto y calibre normal. No se observan linfonodos mediastinicos aumentado de tamaño. Hernia de Bochdaleck izquierda con ascenso de contenido adiposo, parte del polo superior del bazo y de un pequeño nódulo de 14 mm, sin signos de complicación. Mide aproximadamente 109 x 89 x 90 mm en los ejes transverso, anteroposterior y cefalocaudal respectivamente. Esqueleto torácico sin lesiones de aspecto agresivo.
Impresión: Hernia de Bochdaleck izquierda con ascenso de parte del polo superior del bazo, sin signos de complicación.